INFORME DE TC DE TÓRAX
HALLAZGOS: Árbol traqueo-bronquial principal permeable. Parénquima pulmonar sin imágenes de condensación ni nódulos sospechosos. Placas pleurales bilaterales con algunas calcificaciones en el aspecto posterior paravertebral de los lóbulos inferiores. No se identifica derrame pleural. Pericardio sin alteraciones. Corazón de tamaño normal. Calcificaciones de arterias coronarias. Grandes vasos mediastínicos de trayecto y calibre conservados. Calcificación de las paredes del arco aórtico, aorta descendente y del origen del tronco braquiocefálico y arteria subclavia izquierda. Linfonodos mediastínicos de tamaño conservado. No se observa lesiones óseas traumáticas ni destructivas.
IMPRESIÓN: Placas pleurales bilaterales, que pueden estar en contexto de exposición a asbesto. Ateromatosis aortocoronaria.